TC de tórax
Hallazgos: Árbol traqueo-bronquial principal permeable. Moderado neumotórax izquierdo asociado a moderado derrame pleural bilateral discretamente mayor a izquierda. Pulmones hipoinsuflados. Pequeño foco de condensación atelectásico basal izquierdo. Bandas de aspecto atelectásico subsegmentarias basales bilaterales. Corazón aumentado de tamaño, con clips quirúrgicos de cirugía de revascularización miocárdica. Pericardio sin alteraciones. Ateromatosis cálcica del arco aórtico y de arterias coronarias. Leve dilatación del tronco de la arteria pulmonar, mide 31 mm de diámetro. No se observan linfonodos mediastínicos aumentados de tamaño. Fracturas del arco posterior de la 2° al 6° arco costal posterior. Elementos de sutura metálicos esternales sin alteraciones.
Impresión: Fracturas costales izquierdas del 2° al 6° arco costal posterior. Moderado neumotórax izquierdo asociado a moderado derrame pleural bilateral discretamente mayor a izquierda. Atelectasia en el lóbulo inferior izquierdo. Cardiomegalia y cambios postquirúrgicos de cirugía de revascularización miocárdica. Leve aumento de calibre del tronco de la arteria pulmonar Ateromatosis cálcica del arco aórtico y de arterias coronarias.